TC de tórax
Hallazgos: Árbol tráqueo-bronquial principal permeable. Grandes vasos mediastínicos de trayecto y calibre normal. Pulmones bien insuflados, sin sombras de condensación. Nódulo periférico de 2 mm de diámetro en el segmento basal lateral del lobulo inferior derecho, sin variaciones. No se observa derrame pleural. No se observa linfonodos mediastínicos aumentados de tamaño. Aumento de tamaño de las cámaras cardíacas. Derrame pericárdico de leve a moderada cuantía.
Impresión: Pequeño nódulo pulmonar de naturaleza indeterminada estable en tamaño. Cardiomegalia y derrame pericárdico de aparición reciente.